TC de tórax
Descripción de hallazgos: Árbol tráqueo-bronquial principal permeable. Tronco de la arteria pulmonar de hasta 35 cm. Resto de lo vasos mediastínicos de trayecto y calibre normal. Aterosclerosis aórtica y coronaria. Condensación con disminución de volumen en segmentos basales del LID. Bandas atelectásicas basales izquierdas. Derrame pleural laminar derecho. No se observa linfonodos mediastínicos aumentados de tamaño. Corazón de tamaño normal. Calcificaciones en la válvula aórtica. Líquido libre intra-abdominal.
Impresión diagnóstica: Condensación basal derecha que puede ser secundario a neumonía o sólo atelectasia. Discreto derrame pleural. Bandas atelectásicas basales izquierdas. Aumento de calibre del tronco de la arteria pulmonar.